Informe de TC de tórax
Hallazgos: Arbol traqueo- bronquial principal permeable. Parénquima pulmonar sin imágenes de condensación. Pequeño nódulo sólido de 2 mm en el segmento superior del LID, sin cambios respecto al examen previo. No han aparecido nuevos nódulos. No se observan linfonodos mediastínicos aumentados de tamaño. Corazón de tamaño normal. Pericardio sin alteraciones. Grandes vasos mediastínicos de calibre y trayecto normal. Como variante anatómica se observa el origen común del tronco braquiocefálico y la arteria carótida común izquierda. Ateromatosis calcificada de arterias aorta y sus ramas supraaórticas y coronarias. No se observa derrame pleural. Divertículos de colon. Esqueleto torácico sin lesiones destructivas.
Impresión diagnóstica: Nódulo pulmonar sin cambios respecto a examen previo. Ateromatosis calcificada aorto-coronaria. Divertículos de colon.